Tomografía computada de tórax
Descripción de hallazgos: El árbol tráqueo bronquial principal se observa permeable. Las estructuras vasculares mediastínicas no presentan alteraciones. Tronco de la arteria pulmonar de calibre normal. Disminución de volumen del LSI, con abundantes densidades lineales de aspecto cicatricial y bronquiectasias agrupadas. En el segmento apicoposterior del lóbulo inferior izquierdo se identifica opacidad triangular de 6 mm. de diámetro con aspecto de lesión secuelar Nódulo periférico en vidrio esmerilado de 5.7 mm de diámetro, sin variaciones. No se identifica linfonodos mediastínicos aumentados de tamaño. No se observa derrame pleural.
Impresión diagnóstica: Lesiones fibroretráctiles en el lóbulo superior izquierdo, posiblemente secuelas de tuberculosis. Nódulos calcificados y nódulo poligonal de aspecto benigno en el pulmón izquierdo. Nódulo de naturaleza indeterminada en el lóbulo superior derecho, estable en tamaño.